TC de tórax

Descripción de hallazgos:
Árbol tráqueo-bronquial principal permeable. No se observa imágenes de condensación ni nódulos. Banda fibrótica con bronquielectasias por tracción apicoposterior, de aspecto secuelar. Atelectasia lineal en el lóbulo inferior derecho. El parénquima pulmonar no presenta alteración de su arquitectura. Pleura sin alteraciones. Corazón de tamaño normal, sin derrame pericárdico. Grandes vasos mediastínicos de trayecto y calibre normal. No se observa linfonodos mediastínicos aumentados de tamaño. Esqueleto sin lesiones destructivas.

Impresión diagnóstica:
Bronquiectasias cicatriciales en lóbulo superior izquierdo.